Descripción de hallazgos:
Se logra adecuado contraste a nivel de arteria pulmonar y sus ramas segmentarias. Se identifican defectos de llene endoluminales compatibles con trombos en arteria interlobar derecha inferior y segmentarias de lóbulo inferior ipsilateral y en arterias de los segmentos basales inferior izquierdo. Arteria pulmonar de calibre normal, mide hasta 24mm de diámetro. La relación ventrículo derecho - ventrículo izquierdo es menor a 1 y no se observa desviación del tabique interventricular hacia la izquierda. Aorta toráxica, troncos arteriales supra aorticos y arteria pulmonar de calibre normales y permeables. Corazón de tamaño normal, sin derrame pericardico. Árbol tráqueo-bronquial principal de calibre normal y permeable. Pulmones bien insuflados. Condensación basal posterior derecha asociado a áreas de vidrio esmerilado y en periferia del segmento medial del lóbulo inferior izquierdo, lo que puede estar en contexto de infarto pulmonar. Bandas atelectásicas bibasales subsegmentarias. No se observa linfonodos mediastínicos mayores a 10 mm. Sutura metálica en curva mayor del estomago.

Impresión:
Hallazgos compatibles con tromboembolismo pulmonar agudo en los segmentos descritos, asociado a areasde condensación que puede corresponder a infarto pulmonar.